Tomografía computada de tórax
Hallazgos: El árbol tráqueo bronquial principal se observa permeable. Se observa importante patron en panal de abejas bilateral, con gradiente apico basal, de predominio en las bases y en la periferia, con atenuacion en vidrio esmerialdo difuso, con multiples bronquiectasias por traccion. No se observan focos de condensacion. No se identifica derrame derrame pleural. Multiples adenopatias mediastinicas, pretraqueales, paratraqueales, en ventana aortopulmonar y subcarinales. Ateromatosis cálcica aórtica. Aumento de calibre de tronco de arteria pulmonar hasta 37mm.
Impresión: Enfermedad pulmonar intersticial difusa, con patron UIP. Aumento de calibre de arteria pulmonar, que puede estar en contexto de hipertension pulmonar.